Informe de TC de tórax

Hallazgos:
Tráquea permeable. Engrosamiento parietal bronquial. Ocupación del lumen del bronquio lobar inferior derecho, y de los bronquios para los segmentos basales derechos de mayor cuantía que en examen previo. Menor ocupación por contenido hipodenso de los bronquios distales del LM. Ha aparecido ocupación del lumen del bronquio para el segmento basal posterior del LII, no presente en examen previo. El foco de condensación del LM ha disminuido de extensión, persistiendo escaso relleno alveolar, con algunas imágenes nodulares centrolobulillares con morfología de árbol en brote y vidrio esmerilado asociado. El foco de condensación basal derecho ha disminuido levemente de extensión, con áreas de relleno alveolar de predominio hacia los segmentos basales posteriores y nódulos centrolobulillares. Ha aparecido un nuevo foco de relleno alveolar en el segmento basal posterior del LII, con vidrio esmerilado adyacente. Algunas áreas de atenuación en vidrio esmerilado peribroncovasculares en LSD, de mayor cuantía que en examen previo. Opacidades retiuculares periféricas de predominio izquierdo sin cambios. Enfisema pulmonar de predominio parasepral sin cambios. Superficie pleural sin alteraciones. Mínima cantidad de líquido pericárdico laminar. Corazón de tamaño normal. Calcificaciones coronarias Grandes vasos mediastínicos de calibre y trayecto normales. Ateromatosis cálcica aórtica y de vasos supra aórticos. Linfonodos cervicales inferiores izquierdos, mediastínicos e hiliares bilaterales aumentados de tamaño hasta 18 mm, sin cambios. No se observan lesiones óseas traumáticas ni destructivas en el esqueleto torácica.

Impresión:
Los hallazgos visualizados impresionan en el contexto de un compromiso inflamatorio- infeccioso. Disminución de extensión del foco del LM y leve disminución en el LID. Aparición de un foco de condensación en el LII. En el diagnóstico etiológico cabe mencionar una aspiración. Enfisema y algunos signos de enfermedad intersticial sin cambios. Adenopatías mediastínicas e hiliares bilaterales sin variaciones. Ateromatosis aortocoronaria y de troncos supraaórticos.